INFORME DE TC DE TÓRAX
HALLAZGOS: Árbol traqueo bronquial principal permeable. Opacidades lineales en el segmento posterior del lóbulo superior derecho, asociadas a calcificaciones, retracción del parénquima e incurvación de las estructuras broncovasculares, de aspecto postquirúrgico, sin cambios. Persiste opacidad parenquimatosa periférica triangular en el segmento basal posterior del lóbulo inferior derecho, asociada a zonas de retracción. En relación a esta zona, han aparecido 3 nódulos pulmonares, el mayor de 8mm. En el lóbulo superior derecho se identifican 3 nódulos menores de 4mm, dos de ellos no visualizados en examen anterior. Los 2 nódulos pulmonares basales derechos descritos en examen anterior no presentan cambios significativos. En el lóbulo superior izquierdo han aparecido 4 nódulos menores de 3 mm. También ha aparecido un nódulo de 3 mm en el segmento superior del lóbulo inferior izquierdo. Persisten los 3 nódulos pulmonares basales izquierdos sin cambios. No se observan focos de condensación. No se observa derrame pleural ni pericárdico. Grandes vasos mediastínicos de calibre normal. Pequeñas placas calcificadas en arco aórtico. Corazón de tamaño normal. Linfonodos mediastínicos de tamaño normal.
IMPRESIÓN: Nódulos pulmonares bilaterales según lo descrito, algunos de reciente aparición y otros sin variaciones.